TC de tórax

Descripción de hallazgos:
Adecuado contraste de la arteria pulmonar. Extenso defectos de llene en la arteria pulmonares principales derecha e izquierda, que se encuentran muy dilatadas, estos defectos se extienden a las ramas lobares, segmentarias y subsegmentarias de todos los lóbulos. La arteria pulmonar mide 30 mm. Dilatación de cavidades derechas, con aplanamiento del septo interventricular y abombamiento del septo interauricular hacia la izquierda. También hay dilatación de la vena cava inferior y las venas hepáticas. No se observa derrame pericárdico. Aorta de calibre y trayecto normales, con placas de ateroma calcificadas en las paredes. No se observa derrame pleural. Vía aérea principal permeable. Nódulos indeterminados de hasta 3 mm pulmonares bilaterales, no se observa nódulos de aspecto sospechoso ni focos de condensación. Enfisema pulmonar bilateral centrolobulillar y paraseptal extenso. Cambios degenerativos de la columna dorsal. No se identifica lesiones óseas destructivas.

Impresión:
Tromboembolismo pulmonar agudo, con signos sobrecarga ventricular derecha. Extenso enfisema pulmonar.